Hallazgos:
Árbol traqueo-bronquial principal permeable. Fístula tráqueo-cutánea posiblemente secuelar post traqueostomía. Escasas secreciones en el lumen de la tráquea. Algunas bronquiectasias cilíndricas aisladas bilaterales. No se observa imágenes de condensación. Tenues áreas de vidrio esmerilado peribroncovasculares en el lóbulo medio. Bronquiolectasias por tracción asociadas a áreas de retículo intralobulillar apicales bilaterales, de aspecto post actínico. Atelectasia subsegmentaria basal posterior derecha. Pequeños nódulos cisural derecho y en el segmento anterior del LSI calcificado de aspecto benigno. Superficies pleurales y pericardio sin alteraciones. Corazón de tamaño normal. Grandes vasos mediastínicos de trayecto y calibre normales. El tronco de la arteria pulmonar mide 24 mm de diámetro. Placas de ateroma mixtas en el arco aórtico y en el origen de la arteria subclavia izquierda. Reservorio de quimioterapia en región pectoral derecha con extremo distal en VCS. No se observa linfonodos mediastínicos aumentados de tamaño. Disminución de altura del cuerpo vertebral T7 en forma de cuña compatible con fractura por aplastamiento.

Impresión:
Tenues áreas de vidrio esmerilado en el lóbulo medio, que pueden corresponder a focos inflamatorios. Bronquiolectasias bilaterales. Ateromatosis aórtica y de troncos supraaórticos.